Tomografía computada de tórax

Descripción de hallazgos:
Arteria pulmonar permeable y de calibre normal al igual que sus ramas principales y segmentarias sin evidencias de TEP Aorta permeable y de calibre normal Corazon de tamaño conservado No hay derrame pleural. Campos pulmonares sin imágenes de condensación en segmentos visibles